INFORME DE TC DE TÓRAX

DESCRIPCIÓN DE HALLAZGOS:
Vía aérea principal permeable. No se observan focos de condensación ni nódulos pulmonares sospechosos. No se observa derrame pleural ni neumotórax. Grandes vasos mediastínicos de calibre normal. Corazón de tamaño normal. En ventana ósea no se identifica lesiones traumáticas ni destructivas del esqueleto torácico.

IMPRESIÓN:
Examen sin hallazgos patológicos.